TC de tórax
Hallazgos: Árbol tráqueo-bronquial principal permeable. Grandes vasos mediastínicos de trayecto y calibre normal. Placas ateromatosas calcificadas aórticas y coronarias. Pulmones bien insuflados, sin imágenes de condensación ni nódulos sospechosos. No se observa derrame pleural. Linfonodos mediastínicos menores de 10 mm. Corazón de tamaño normal.
Impresión: Ateromatosis calcica de la aorta y arterias coronarias.